INFORME DE TC DE TÓRAX

DESCRIPCIÓN DE HALLAZGOS:
Examen técnicamente adecuado, con buena opacificación de la arteria pulmonar y sus ramas. No se observan defectos de llene en el árbol arterial pulmonar compatibles con trombos. Tronco de la arteria pulmonar de 30 mm de diámetro. Cámaras cardiacas con relación VD/VI < 1. Grandes vasos mediastínicos de calibre y trayecto normales. Ateromatosis de la aorta. No se observan linfonodos mediastínicos aumentados de tamaño. Leve derrame pleural bilateral, mayor a derecha. Pericardio sin alteraciones. Árbol traqueo-bronquial principal permeable. Pulmones con atelectasia parcial de ambos lóbulos inferiores. No se observan focos de condensación ni nódulos sospechosos. Esqueleto torácico sin lesiones traumáticas ni infiltrativas evidentes. Enfisema bilateral de las partes blandas de la pared toracoabdominal anterolateral . Catéter venoso central derecho con extremo distal en el tronco venoso braquiocefálico derecho.

IMPRESIÓN:
Examen sin evidencias de tromboembolismo pulmonar. Aumento de calibre del tronco de la arteria pulmonar. Derrame pleural bilateral leve con atelectasia parcial los lóbulos inferiores. Enfisema de las partes blandas toracoabdominales bilaterales.